TC de tórax

Hallazgos:
Disminución del volumen pulmonar. Árbol traqueo-bronquial principal permeable. Leve engrosamiento parietal bronquial. Se observa un patrón reticular predominantemente periférico con gradiente apicobasal asociado a bronquiectasias y bronquiolectasias por tracción, más evidentes en los segmentos basales posteriores de ambos lóbulos inferiores. No se identifica panalización. No se identifican nódulos sospechosos. Superficie pleural y pericardio sin alteraciones. Las cavidades cardíacas derechas son prominentes. Tronco de la arteria pulmonar se encuentra aumentado de calibre, mide 38 mm de diámetro. Aorta ascendente mide 36 mm. Resto de grandes vasos mediastínicos de calibre y trayecto conservados. Placas ateromatosas parietales aórticas. No se observa linfonodos mediastínicos aumentados de tamaño. En el arco anterior de la séptima costilla derecha, se identifica una imagen esclerótica bien definida, que no determina reacción perióstica ni expansión ósea, de carácter no agresiva, compatible con un foco de enostosis. Lesión lítica y esclerótica del cuerpo esternal con leve aumento de partes blandas adyacentes. Pequeña lesión de borde esclerótico en la onceava costilla derecha. Hernia hiatal con ascenso del fondo gástrico. Adenopatía periesofágica de 14 mm de diámetro menor. Tiroides estructura heterogénea, con calcificación puntiforme en su interior.

Impresión:
Lesión lítica esternal de aspecto agresivo, compatible con implante secundario. La lesión costal derecha podría tener el mismo origen. Hernia hiatal por deslizamiento. Adenopatía perigástrica. Enfermedad pulmonar intersticial difusa fibrosante, con patrón de probable UIP. Signos de hipertensión pulmonar.